Informe de TC de tórax

Descripción de hallazgos:
Vía aérea principal permeable. Pulmones poco insuflados. Focos parcheados de vidrio esmerilado y condensación de predominio periférico y peribroncovascular, mayor en lóbulos inferiores. Bandas atelectásicas subsegmentarias en el lóbulo medio y ambos lóbulos inferiores. Pequeño nódulo sólido de 2 mm con patrón de calcificación benigna en segmento basal lateral izquierdo (imagen 194). No identifico derrame pleural ni neumotórax. Corazón de tamaño normal, sin derrame pericárdico significativo. Adenopatía paratraqueales derechas de hasta 10 mm. Esqueleto torácico sin de lesiones de aspecto agresivo. Clips metálicos en lecho vesicular.

Impresión:
Neumonía multifocal con patrón altamente sugerente de COVID 19. Bandas atelectásicas subsegmentarias en el lóbulo medio y ambos lóbulos inferiores. Adenopatías paratraqueales derechas.